Hallazgos:
Artefactos de movimiento. Examen técnicamente adecuado, con buena opacificación de la arteria pulmonar y sus ramas. No se observan defectos de llene en el árbol arterial pulmonar compatibles con trombos. Tronco de la arteria pulmonar de 27 mm de diámetro. Relación VD/VI < 1. Grandes vasos mediastínicos sin alteraciones. No se observan linfonodos mediastínicos aumentados de tamaño. Sonda enteral avanzada a traves del esófago hacia abdomen. Corazón de tamaño normal. Superficies pleurales y pericardio sin alteraciones. Árbol traqueo-bronquial principal permeable. Pulmones adecuadamente insuflados, se observan focos de relleno alveolar bibasales. Algunas i magines con desnisidad cálcica en el parémquima pulmonar del lóbulo inferior derecho Cambios degenerativos del esqueleto torácico..

Impresión:
Examen sin evidencias de tromboembolismo pulmonar. Focos de relleno alveolar en ambas bases pulmonares.